Tomografía computada de tórax

Descripción de hallazgos:
Árbol tráqueo-bronquial principal permeable. Grandes vasos mediastínicos de trayecto y calibre normal. Pulmones bien insuflados, sin sombras de condensación. Pequenos nodulos pulmonares solidos menores de 5 mm, sin cambios con respecto a tomografias previas. No se observa derrame pleural. No se observa linfonodos mediastínicos aumentados de tamaño. Corazón de tamaño normal.

Impresión:
Nódulos pulmonares de naturaleza indeterminada sin variaciones respecto a examen de Diciembre 2010.